Hallazgos:
Aorta torácica permeable, sin imágenes parietales espontáneamente hiperdensas, con placas de ateroma parietales calcificadas. Prótesis de aorta ascendente, que se extiende desde la región distal a la unión sinotubular hasta el origen del tronco arterial braquiocefálico, sin alteraciones. Pequeño flap de disección residual proximal a la prótesis y en la primera porción del tronco arterial braquiocefálico. Las medidas de la raíz de la aorta son (en mm): - Plano valvular: 24. - Región sinusal: 36. - Unión sinotubular: 30. - Aorta ascendente: 29. Orígenes de tronco celiaco, arteria mesentérica superior y arterias renales sin alteraciones. Tronco de la arteria pulmonar de calibre normal. Leve aumento de tamaño del ventrículo derecho. Linfonodos mediastínicos de tamaño normal. Vía aérea principal permeable. No se observan focos de condensación. Bronquiectasias cilindricas y varicosas en el segmento posterior del LSD con densidades nodulares centrolobulillares compatibles con impactación mucosa de la via aérea pequeña. Nódulos pulmonares de 3 mm en segmento anterior del lóbulo superior y en el segmento superior del lóbulo inferior a derecha. No se observa derrame pleural. Nódulos tiroideos hipodensos bilaterales, el mayor de 8 mm a izquierda. Pequeñas imágenes quísticas renales bilaterales. Electrodos epicárdicos. Alambres de cerclaje esternales continuos. Clips metálicos en región pectoral derecha.

Impresión:
Control de disección aórtica tipo A operada sin evidencias de complicación. Pequeños nódulos pulmonares derechos de naturaleza indeterminada. Ateromatosis cálcica aórtica.